Informe de TC de tórax
Descripción de hallazgos: Examen técnicamente adecuado, con buena opacificación de la arteria pulmonar y sus ramas. No se observa defectos de llene sugerentes de trombos. Tronco de la arteria pulmonar mide 27 mm. Grandes vasos mediastínicos de trayecto y calibre normal. Cámaras cardíacas de tamaño normal, con relación VD/VI < a 1. No se observa derrame pericárdico. Adenopatías paratraqueal superior e inferior derecha, subcarinal e hiliar derecha de hasta 12 mm. Superficies pleurales sin alteraciones. Vía aérea central permeable. Engrosamiento de las paredes bronquiales, mayor en LII. Enfisema paraseptal substancial y moderado centroacinar. Opacidades en vidrio esmerilado parcheadas y extensos focos de condensación de predominio periférico que comprometen todos los lóbulos pulmonares, en mayor medida los inferiores. Se asocian dilataciones bronquiolares y pequeñas áreas quísticas subpleurales en el aspecto posterior de lóbulos inferiores. Disminución de la densidad hepática. No se observa lesiones óseas de aspecto agresivo. Cambios degenerativos de la columna cervical y dorsal.
Impresión: Sin evidencia de tromboembolismo pulmonar. Hallazgos pulmonares altamente sugerentes de neumonía por COVID-19. Adenopatías hialiares y mediastínicas de aspecto reactivo. Moderado enfisema pulmonar. Esteatosis hepática.